Tomografía computada de tórax
Hallazgos: Vía aérea principal permeable. No se observa focos de condensación ni nódulos pulmonares sospechosos. No se observa signos de enfermedad pulmonar intersticial. No se observa derrame pleural. Grandes vasos del mediastino de trayecto y calibre conservados. Corazón de tamaño normal. Mínimo engrosamiento pericárdico asociado a discreta cantidad de líquido. Linfonodos cervicales inferiores, supraclaviculares, axilares bilaterales de hasta 18 mm. Linfonodos mediastínicos retrocrurales derechos de hasta 9 mm, los restantes grupos mediastínicos de tamaño normal. Imagen hipodensa de aspecto quístico hepática izquierda de 26 mm. Esqueleto torácico sin lesiones sustitutivas. Nódulo hipodenso tiroideo derecho de 8 mm.
Impresión: Adenopatías cervicales inferiores, supraclaviculares y axilares bilaterales y mediastínicas retrocrurales derechas, inespecíficas. Pequeño nódulo tiroideo derecho.